Tomografía computada de tórax

Antecedentes clínicos de tos crónica. Tabaquismo. EPOC. Hallazgos. Tráquea y bronquios de calibres normales, permeables. Algunos divertículos traqueales. Leve engrosamiento de las paredes bronquiales bilateral. Nódulo de 3 mm en bifurcación de bronquio segmentario basal lateral del lóbulo inferior derecho, inespecífico, que no estaba presente en cortes de tórax de tomografía de abdomen de octubre de 2018, pudiera corresponder a secreciones. Enfisema pulmonar centrolobulillar moderado y en menor medida paraseptal. Atelectasias subsegmentarias en lóbulos inferiores y lóbulo medio. No se identifica áreas de condensación ni otras lesiones nodulares pulmonares. Nódulo calcificado en lóbulo superior derecho de 3 mm, benigno. No hay evidencia derrame pleural. Calcificaciones en arterias coronarias y en anillo valvular mitral. Corazón aumentado de tamaño a expensas de aurícula izquierda. Arteria pulmonar de 29 mm. Aorta de calibre y trayecto normales, con placa ateroma calcificadas en el cayado. Calcificación en troncos vasculares supraaórticos. No se identifica adenopatías en mediastino ni axilares. Cambios degenerativos y desviación dextroconvexa de la columna dorsal. No se identifica lesiones óseas destructivas.

Impresión:
Moderado enfisema pulmonar. Ateromatosis aortocoronaria. Dilatación auricular izquierda.